TC de tórax
Hallazgos: Árbol tráqueo-bronquial principal permeable. Grandes vasos mediastínicos de trayecto y calibre normal. Tronco de la arteria pulmonar mide 23 mm. La aorta ascendente mide 23 mm y la aorta descendente mide 23 mm. Pulmones bien insuflados, sin imágenes de condensación. Persiste nódulo paracisural a nivel del lóbulo medio, de 3 mm, sin cambios. No se observa derrame pleural. No se observa linfonodos mediastínicos aumentados de tamaño. Corazón de tamaño normal.
Impresión: Nódulo pulmonar derecho de naturaleza indeterminada, sin cambios respecto a examen previo de enero del 2012.